Informe de TC de tórax

Descripción de hallazgos:
Árbol traqueo-bronquial principal permeable. Leve aumento del diámetro sagital de la tráquea y escasas secreciones en su lumen. Pulmones sin imágenes de condensación. Nódulo solido de 6 mm en el segmento basal posterior del LII (imagen 243). Persiste nódulo poligonal menor de 5 mm en la língula, con aspecto de linfonodo intrapulmonar. El nódulo presente previamente en el LSD ya no es visible. Mínimo enfisema paraseptal. Superficies pleurales y pericardio sin alteraciones. Corazón de tamaño comentado, por dilatación de las cámaras izquierdas. Calcificaciones en arterias coronarias. Grandes vasos mediastínicos de trayecto y calibre normales. Tronco pulmonar de calibre normal. No se observa linfonodos mediastínicos mayores de 10 mm. Cambios quirúrgicos de esófago - entero anastomosis. No se observa lesiones óseas infiltrativas.

Impresión:
Pequeño nódulo pulmonar en el LII, de naturaleza indeterminada. Mínimo enfisema paraseptal. Cardiomegalia. Ateromatosis coronaria.